Tomografía computada de tórax
Hallazgos: Árbol traqueo-bronquial principal permeable. Ya no se identifica los focos de vidrio esmerilado bibasales descritos en el estudio previo, sólo persisten escasas densidades centrolobulillares en el segmento basal posterior del lóbulo inferior derecho. No se observa nódulos pulmonares mayores de 4 mm, Atelectasias subsegmentarias bibasales. Tenues cambios fibróticos pulmonares paramediastínicos superiores, inespecíficos, sin variaciones. Superficies pleurales y pericardio sin alteraciones. Corazón de tamaño normal. Grandes vasos mediastínicos de trayecto y calibre normales. No se observa linfonodos mediastínicos aumentados de tamaño. Esqueleto torácico sin lesiones traumáticas ni infiltrativas evidentes. Reservorio subcutáneo pectoral derecho con catéter con extremo distal en vena cava superior.
Impresión: Sin evidencias de diseminación secundaria. Resolución de los focos inflamatorios bibasales.